Informe de TC de tórax
Hallazgos: Árbol traqueo-bronquial principal permeable. Pulmón derecho adecuadamente insuflado. Neumotórax izquierdo en leve cuantía. No se observan nódulos mayores a 4 mm. Pequeñas opacidades basales posteriores izquierdas de aspecto contuso. Superficies pleurales y pericardio sin alteraciones. Corazón de tamaño normal. Grandes vasos mediastínicos de trayecto y calibre normales. No se observan linfonodos mediastínicos aumentados de tamaño. Fractura del octavo arco costal posterior izquierdo, sin desplazamiento significativo. Leve enfisema de las partes blandas adyacentes a la fractura costal.
Impresión diagnóstica: Fractura del octavo arco costal posterior izquierdo. Neumotórax izquierdo. Pequeñas opacidades basales posteriores izquierdas de aspecto contuso.